Informe de TC de tórax
Hallazgos: Árbol traqueo bronquial principal permeable, de calibre normal. En el parénquima pulmonar se demuestra un nódulo no calcificado, ubicado en el segmento ápico posterior del lóbulo superior izquierdo y que mide 3 mm. No hay derrame pleural. Los grandes vasos mediastínicos son de calibre normal. Corazón de tamaño normal. Extensas calcificaciones e imágenes de stent en las arterias coronarias. Esófago torácico de características normales.
Impresión: Pequeño nódulo pulmonar del lóbulo superior izquierdo, más probablemente benigno.